Tomografía computada de tórax
Descripción de hallazgos: Se logra adecuado contraste a nivel de arteria pulmonar y sus ramas segmentarias. No se identifican defectos de llene endoluminales compatibles con trombos. Arteria pulmonar de calibre normal, mide hasta 27 mm de diámetro maximo. La relación ventrículo derecho - ventrículo izquierdo es menor a 1 y no se observa desviación del tabique interventricular hacia la izquierda. Aorta toráxica, troncos arteriales supra aorticos y arteria pulmonar de calibre normales y permeables. Corazón muestra crecimiento auricular derecho, sin derrame pericardico. Árbol tráqueo-bronquial principal de calibre normal y permeable. Pulmones bien insuflados, con foco de opacidad mixto en vidrio esmerilado y condensación, en base derecha. En los lóbulos superiores se observa disminución de volumen y retracción con focos de relleno alveolar de distribución periférica. Bronquiectasias cilíndricas y varicosas de distribución difusa asociado a impactación mucosa de la vía aérea. En el segmento lateral del lóbulo inferior izquierdo persiste nódulo de 20mm y amplia base pleural. No hay derrame pleural ni neumotórax. No se observa linfonodos mediastínicos mayores a 10 mm.
Impresión diagnóstica: Examen negativo para tromboembolismo pulmonar actual Bronquiectasias cilíndricas difusas . Nuevo foco de condensación basal derecho. Nódulo pleural basal izquierdo sin cambio significativo respecto a examen previo.